TOMOGRAFÍA COMPUTADA DE TÓRAX

DESCRIPCIÓN DE HALLAZGOS:
Árbol traqueo-bronquial principal permeable. Tubo endotraqueal bien posicionado. Pulmones adecuadamente insuflados, sin imágenes de condensación ni nódulos. Bandas atelectásicas en los segmentos basales mediales y posteriores de ámbos lobulos inferiores. Superficies pleurales sin alteraciones. Corazón de tamaño normal. Leve derrame pericárdico. Grandes vasos mediastínicos de trayecto y calibre normales. Contenido esofágico hasta el nivel de la tiroides. No se observan linfonodos mediastínicos aumentados de tamaño. Cambios degenerativos en la columna torácica.

IMPRESIÓN:
Bandas atelectasicas en los segmentos basales de ámbos lobulos inferiores. Leve derrame pericárdico.